TC DE TÓRAX

DESCRIPCIÓN DE HALLAZGOS:
Adecuado contraste de la arteria pulmonar y sus ramas principales. No se observa defectos de llene sugerentes de trombos. Tronco arterial pulmonar de calibre normal. Corazón de tamaño normal. No se observa derrame pericárdico. Aorta torácica permeable de calibre normal. Dilatación de arterias bronquiales hasta 3 mm desde la aorta descendente proximal. No se observa derrame pleural. Linfonodos paratraqueales superiores derechos, hiliares derechos y subcarinales aumentados de tamaño hasta 11 mm. Glándula tiroides muy pequeña. Traqueal permeable, con secreciones en el lumen. Oclusión completa por contenido hipodenso del bronquio intermedio, el que se extiende de forma parcial hacia los bronquios segmentarios del lóbulo superior derecho y lóbulo medio y extensamente al lóbulo inferior derecho. También hay secreciones ocupando los bronquios segmentarios y subsegmentarios del lóbulo inferior izquierdo. Bronquiectasias varicosas y cilíndricas en los lóbulos inferiores y lóbulo medio. Focos de relleno alveolar peribroncovasculares en el lóbulo inferior derecho. Destaca al menos tres focos nodulares de relleno alveolar cavitados, el mayor de 24 mm en el segmento lateral del lóbulo medio. Nódulos centrolobulillares con morfología en "árbol en brote" en los lóbulos inferiores y, en menor medida, en lóbulo medio y segmento posterior del lóbulo superior derecho. El parénquima pulmonar presenta un patrón de atenuación en mosaico, con disminución del número estructuras vasculares en las regiones de menor densidad. Esqueleto torácico sin lesiones infiltrativas o traumáticas. Atrofia muscular difusa.

IMPRESIÓN DIAGNÓSTICA:
Sin evidencias de tromboembolismo pulmonar. Focos de relleno alveolar bilaterales, algunos cavitados, según lo descrito y signos de bronquiolitis infecciosa bilateral, con signos de obstrucción bronquial por secreciones, considerar origen aspirativo. Bronquiectasias bilaterales y algunos signos de bronquiolitis constrictiva. Dilatación de arterias bronquiales. Adenopatías mediastínicas e hiliares derechas.